TC de tórax
Descripción de hallazgos: Se logra adecuada opacificación de la arteria pulmonar y de sus ramas principales, no identificando defectos de llene categóricos sugerentes de trombos. Corazón de tamaño normal, con adecuada relación del ventrículo derecho e izquierdo. Tronco de la arteria pulmonar de calibre normal, mide 26 mm. Aorta torácica de calibre normal en todos sus segmentos, con placas ateromatosas calcificadas en el arco y aorta descendente. Vía aérea central principal permeable. Leve engrosamiento bronquial bilateral. Parénquima pulmonar sin focos de condensación. Pequeño nódulo de 5 mm en la língula (imagen 151). Enfisema centroacinar no confluente y quistes enfisematosos bilaterales. Nódulo parcialmente calcificado en segmento lateral del lóbulo inferior derecho, de aspecto benigno. No se observa derrame pleural. Pequeños defectos diafragmáticos posteriores bilaterales, con ascenso de tejido adiposo y sin signos de complicación. Pericardio fino, sin derrame. No identifico adenopatías mediastínicas. Linfonodos hiliares bilaterales de hasta 8 mm, inespecíficos. Esqueleto torácico sin lesiones agresivas. Lesiones líticas en cuerpos vertebrales de T3, T9 , T10 y T12, con aspecto de hemangiomas. Escasos divertículos colónicos, en segmentos visibles del colon descendente.
Impresión diagnóstica: Estudio negativo para tromboembolismo pulmonar. Enfisema pulmonar leve. Nódulo pulmonar en língula, de naturaleza indeterminada. Ateromatosis aórtica y de vasos supraaórticos. Divertículos colónicos.